Hallazgos:
Adecuado contraste de arteria pulmonar y ramas segmentarias. Defecto de llene en rama subsegmentaria basal posterior del lóbulo inferior derecho compatible con trombo. Arteria pulmonar de calibre normal, mide 27 mm en el tronco. Cámaras cardiacas de tamaño normal, sin desviación de septo y con relación VD/VI menor a 1. Finas calcificaciones en el plano valvular mitral. Aorta de calibre normal, con placas de ateroma calcificadas parietales aórticas. Árbol tráqueo-bronquial principal permeable. No se observa imágenes de condensación. Atelectasias subsegmentarias en lóbulos inferiores. No se observa derrame pleural ni neumotórax. Linfonodos mediastínicos de tamaño normal. Tiroides aumentada de tamaño, con nódulos hipodensos bilaterales de hasta 17 mm. Pequeña hernia hiatal por deslizamiento. Lesión lítica expansiva asociada a pequeña masa de partes blandas en el 5to arco costal anterior derecho.

Impresión:
Tromboembolismo pulmonar subsegmentario derecho sin signos de sobrecarga ventricular derecha. Ateromatosis cálcica aórtica. Bocio nodular. Lesión lítica expansiva con componente de partes blandas costal derecha de naturaleza indeterminada. Pequeña hernia hiatal por deslizamiento.